TC de tórax

Hallazgos:
Árbol bronquial principal permeable. No se observan imágenes de condensación ni nódulos mayores a 4 mm. Pleura y pericardio sin alteraciones. Corazón de tamaño conservado. Grandes vasos mediastínicos de trayecto y calibre conservados. Linfonodos mediastínicos prevasculares, paratraqueales superiores derechos y subaórticos, todos menores de 10 mm. Linfonodos supraclaviculares bilaterales de hasta 13 mm a izquierda y axilares bilaterales de hasta 12 mm a izquierda. Esqueleto sin lesiones destructivas.

Impresión:
Linfonodos axilares y supraclaviculares aumentados de tamaño.